Tomografía computada de tórax

Hallazgos:
Árbol traqueo-bronquial principal permeable. Leve engrosamiento bronquial. Focos de condensación basal posterior y lateral del lóbulo inferior derecho y basal posterior del lóbulo inferior izquierdo. Pequeños nodulillos en vidrio esmerilado de distribución centrolobulillar en el segmento posterior del lóbulo superior derecho y en la língula superior. Bandas atelectásicas basales bilaterales. Superficies pleurales y pericardio sin alteraciones. Corazón de tamaño normal. Grandes vasos mediastínicos de trayecto y calibre normales. Ateromatosis del arco aórtico, de arterias coronarias y vasos supraaórticos. No se observan linfonodos mediastínicos aumentados de tamaño. Esqueleto torácico sin lesiones.

Impresión:
Focos de condensación ni basales, asociado a algunas opacidades en vidrio esmerilado, sugerente de proceso inflamatorio infeccioso en evolución.